TC de tórax
Hallazgos: Tubo de traqueostomía bien posicionados. Tráquea y bronquios permeables. Leve engrosamiento bronquial. En los lóbulos superiores se observan algunas opacidades en vidrio esmerilado, particularmente en el segmento posterior derecho Ascenso del hemidiafragma izquierdo. Condensación y atelectasia en el pulmón izquierdo que compromete el lóbulo inferior y la língula. Leve derrame pleural izquierdo. Grandes vasos de trayecto y calibre conservado. Corazón de tamaño normal. Linfonodos mediastínicos sin alteraciones. Cambios post quirúrgicos en la región cervical. Suturas metálicas esternales. Gas en el trayecto de la esternotomía con separación de los cabos de hasta 11 mm. No se identifican colecciones. Suturas metálicas en piel.
Impresión diagnóstica: Ascenso del hemidiafragma izquierdo. Atelectasia y condensación en el lóbulo inferior izquierdo y língula. Opacidades en vidrio esmerilado en los lóbulos superiores que pueden corresponder a un compromiso inflamatorio. Leve derrame pleural izquierdo. Cambios post quirúrgicos cervicales y en el mediastino. Dehiscencia de la esternotomía.